TC de tórax
Descripción de hallazgos: Examen técnicamente adecuado, con buena opacificación de la arteria pulmonar y sus ramas. Se observa extenso defecto de llene en la rama principal de la arteria pulmonar derecha con extensión a la rama del lóbulo inferior y sus ramas segmentarias basales compatibles con trombos. Además se observa defecto de llene en la rama de la arteria pulmonar del lóbulo inferior izquierdo y las ramas de sus segmentos basales. Tronco de la arteria pulmonar de 27 mm de diámetro. Cámaras cardiacas de tamaño aumentado, con relación VD/VI mayor a 1. Grandes vasos mediastínicos sin alteraciones. No se observan linfonodos mediastínicos aumentados de tamaño. Superficies pleurales sin alteraciones. Leve derrame pericárdico. Árbol traqueo-bronquial principal permeable. Pulmones adecuadamente insuflados, con extensos focos de condensación en ambos lóbulos pulmonares inferiores, de mayor magnitud a derecha, de base pleural y con áreas en vidrio esmerilado compatibles con focos de infarto pulmonar. Barras de osteosíntesis en columna dorsal.
Impresión diagnóstica: Extenso tromboembolismo pulmonar bilateral con focos de condensación en ambos lóbulos inferiores compatibles con infartos y signos de sobrecarga ventricular derecha. Leve derrame pericárdico.